HALLAZGOS:
Examen técnicamente adecuado, con buena opacificación de la arteria pulmonar y sus ramas. No se observan defectos de llene en el árbol arterial pulmonar compatibles con trombos. Tronco de la arteria pulmonar de 25 mm de diámetro. Cámaras cardiacas de tamaño conservado, con relación VD/VI < 1. Pericardio sin alteraciones. Grandes vasos mediastínicos sin alteraciones. No se observan linfonodos mediastínicos aumentados de tamaño. Derrame pleural bilateral de leve cuantía asociado a atelectasias pasivas. Árbol traqueo-bronquial principal permeable. No se observa imágenes de condensación. En la periferia del segmento lateral del lóbulo medio se identifica un nódulo de 6 mm (imagen 160), de naturaleza indeterminada. Esqueleto torácico sin lesiones traumáticas destructivas evidentes.

IMPRESIÓN:
Examen sin evidencias de tromboembolismo pulmonar. Derrame pleural bilateral leve. Nódulo pulmonar derecho de naturaleza indeterminada.